INFORME DE TC DE TÓRAX
HALLAZGOS: Árbol tráqueo-bronquial principal permeable. Pequeño nódulo tiroideo izquierdo, mide 7,5 mm. Grandes vasos mediastínicos de trayecto y calibre normal. Pulmones bien insuflados, sin sombras de condensación ni nódulos. No se observa derrame pleural. Linfonodos prominentes en ventana aorto pulmonar y paratraqueales menores a 10 mm Corazón de tamaño normal. Pectum excavatum
IMPRESIÓN DIAGNÓSTICA: Linfonodos prominentes mediastínicos. Pectum excavatum. Nódulo tiroideo izquierdo.